Informe de TC de tórax
Descripción de hallazgos: Tráquea y bronquios permeables. No se observan imágenes de condensación pulmonar. El pequeño nódulo pulmonar de 4 mm en el segmento basal lateral del lóbulo inferior izquierdo no ha presentado cambios ( imagen 240). No han aparecido nuevos nódulos pulmonares mayores de 5 mm. Superficie pleural y pericárdica sin alteraciones. Corazón de tamaño normal. Aorta y grandes vasos mediastínicos de trayecto y calibre normales. No se identifican linfonodos mediastínicos ni hiliares mayores de 10 mm. No han aparecido lesiones óseas de aspecto infiltrativo. Hernia hiatal por deslizamiento.
Impresión: Control de nódulo pulmonar, sin variaciones significativas. Hernia hiatal.